Tomografía computada de tórax
Antecedentes clínicos: Control de nódulos pulmonares. No se dispone exámenes previos.
Hallazgos: Vía aérea principal permeable. No se observan imágenes de condensación. Nódulo pulmonar sólido poligonal de 5 mm en el segmento medial del lóbulo medio (imagen 135) con aspecto de linfonodo intra-pulmonar. nódulo de 8 mm periférica del segmento lateral del lóbulo medio (192). Atelectasias lineales en ambas bases pulmonares y língula. Leve derrame pleural derecho. Pericardio fino. Corazón aumentado de tamaño a expensas de ambas aurículas. Grandes vasos mediastínicos de calibre y trayecto normales. El tronco de la arteria pulmonar es de 24 mm de diámetro. Ateromatosis aorto-coronaria. Nódulo de contorno lobulado con densidad líquida (5 UH) mediastínico prevascular de 12 x 19 mm, que contacta el pericardio. No se observa lesiones óseas traumáticas ni destructivas en el esqueleto torácico. Calcificación mamaria izquierda. Marcapaso en región pectoral izquierda con dos electrodos continuos con extremos distales en orejuela derecha y tercio apical del VD. En las porciones visibles del abdomen destaca de leve cantidad de líquido libre perihepático y periesplénico, así como aumento de densidad del tejido adiposo del mesenterio.
Impresión diagnóstica: Nódulo pulmonar del lóbulo medio, de naturaleza indeterminada. Leve derrame pleural derecho. Dilatación biauricular. Ateromatosis aórtico-coronaria. Nódulo mediastínico prevascular con densidad líquida, inespecífico, pudiera corresponder a un quiste pericárdico o ser de origen tímico. Ascitis leve.